Hallazgos: Persisten numerosas opacidades focales pulmonares de distribución peribroncovascular, algunas de ellas en vidrio esmerilado y la mayoría de aspecto nodular y con broncograma aéreo. Se comparan algunas de ellas con estudios previos. SEGMENTOS 09/07/2011 (mm) 13/12/2011 (mm) 25/04/2013 Anterior del LSD (vidrio esmerilado) 17 16.4 11 LID (vidrio esmerilado) 17.6 17.6 10 Basal lateral LII (nodular) 5,5 4,7 3 Apicoposterior LSI (nodular) 5 5 4 Anterior LSI (nodular) 8 8 7 Língula 12.5 12.2 12 Hay también otras opacidades nodulares que no han presentado cambios. Leve dilatación bronquial en el lóbulo medio y língula. No han aparecido linfonodos mediastínicos aumentados de tamaño. Linfonodo calcificado hiliar derecho de 8 mm. Las estructuras vasculares mediastínicas de calibre normal. Placas calcificadas en las paredes aórticas. Corazón de tamaño normal.
Impresión: Enfermedad pulmonar multifocal de distribución peribronquial, con lesiones nodulares y en vidrio esmerilado que permanecen estables o han disminuido en tamaño con respecto a estudios previos.